Tomografía computada de tórax

Descripción de hallazgos:
Aorta torácica de calibre conservado en todos sus segmentos. Pequeña imagen hipodensa adosada a la pared anterior del arco aórtico adyacente al origen de los troncos supraaórticos que en estudio prequirúrgico no era visible. Cambios de reemplazo de válvula tricúspide con prótesis biológica. En particular no se identifica filtración del medio de contraste ni seudoaneurismas en relación a la aorta. Tampoco se observan colecciones significativas de aspecto hemático en mediastino. Ya no se identifica el trombo en relación a la arteria interlobar derecha y tampoco aquellos que se extendían hacía ramas del lóbulo medio y lóbulo inferior derecho, observando en este control repermeabilización de las ramas arteriales los segmentos basales del lóbulo inferior derecho. Persisten los defectos de llene en ramas para el segmento basal posterior del lóbulo inferior izquierdo. Tronco de la arteria pulmonar de 20 mm de diámetro, que ha disminuido significativamente de calibre. Cámaras cardíacas de tamaño conservado, que actualmente muestran una adecuada relación entre el VD y VI. No identifico signos de hemopericardio. Derrame pleural derecho que ha aumentado levemente, siendo de leve a moderada cuantía y con densidad líquida. El derrame pleural a derecha en algunas zonas superiores muestra un contorno convexo, lo que sugiere loculación. Se ha agregado leve a moderado derrame pleural izquierdo. Persisten los nódulos pulmonares bilaterales, algunos de ellos con resolución de la cavitación. focos de condensación más pequeños, particularmente los periféricos del lóbulo superior derecho, muestran mayor cavitación y aumento de su densidad. Han aumentado las imágenes de consolidación del espacio aéreo y en vidrio esmerilado en ambos lóbulos inferiores, particularmente en la base pulmonar derecha. Pequeñas adenopatías en mediastino e hiliares de hasta 11 mm, posiblemente reactivas. Vía venosa subclavia izquierda con extremo distal en aurícula derecha. Suturas de esternotomía en línea media, continuas. No se definan colecciones significativas en relación a la pared anterior del tórax.

Impresión diagnóstica:
Cambios postquirúrgicos de reemplazo valvular tricuspídeo. Resolución de las imágenes de tromboembolismo del árbol arterial pulmonar derecho, persistiendo algunos trombos en ramas segmentarias del lóbulo inferior izquierdo. Se han resuelto los signos de sobrecarga ventricular derecha. Aumento de tamaño y densidad de los focos de condensación de ambos lóbulos inferiores, así como también el compromiso por vidrio esmerilado. Estos focos pueden corresponder a infartos pulmonares de origen embólico - séptico. Dado el antecedente de referencia, considerar la posibilidad de un componente hemorrágico agregado. Leve a moderado derrame pleural bilateral, a derecha con signos de loculación. Pequeña imagen hipodensa adosada a la pared de arco aórtico, que puede corresponder a un trombo adherido o estar en relación a cambios en relación a sitio de canulación vascular. Correlacionar con antecedentes. Resto del estudio sin nuevos hallazgos.